Tomografía computada de tórax

Descripción de hallazgos:
Tráquea y bronquios principales permeables. Estructuras vasculares mediastínicas de trayecto y calibre normales. No se observa linfonodos mediastínicos aumentados de tamaño. Corazón de tamaño normal. Pericardio fino. No se observan nódulos pulmonares sospechosos ni foco de condensación pulmonar.

Impresión:
Sin hallazgos patológicos significativos. Superficie pleural y lisa.